Informe de TC de tórax
Descripción de hallazgos: Pulmones hipoinsuflados y artefacto de movimiento respiratorio. Vía aérea principal permeable, con secreciones traqueales y en bronquios segmentarios y subsegmentarios de lóbulos inferiores. Divertículo traqueal póstero-lateral derecho de 13 mm. Engrosamiento parietal bronquial difuso, mayor en lóbulos inferiores. Opacidades parcheadas y algunas nodulares en vidrio esmerilado en lóbulos inferiores, mayor a izquierda. No se observan focos de condensación ni nódulos sospechosos evidentes. Superficies pleurales sin alteraciones. Corazón levemente aumentado de tamaño. Calcificaciones coronarias. Cambios postquirúrgicos de revascularización miocárdica. Pericardio fino. Tronco de la arteria pulmonar de 33 mm. Restantes grandes vasos mediastínicos de calibre normal. Ateromatosis aórtica y de vasos supraaórticos. Adenopatías paratraqueales inferiores e hiliares derechas de hasta 14 mm. Hernia hiatal con ascenso de parte del ligamento gatrohepático y de la unión gastroesofágica al tórax. Divertículos colónicos sin signos de complicación. Hernia de línea media supraumbilical que contiene tejido adiposo, no complicada. No se observan lesiones óseas de aspecto agresivo. Leve irregularidad del cuerpo esternal distal, de aspecto secuelar. Foco de enostosis costal derecho. Alambres de esternotomía continuos.
Impresión: Bronquiolitis infecciosa de lóbulos inferiores concordante con etiología aspirativa. Adenopatías mediastínicas e hiliares derechas. Cardiomegalia de predominio izquierdo. Dilatación del tronco de la arteria pulmonar, que puede estar en el contexto de hipertensión pulmonar. Ateromatosis aortocoronaria y supraaórtica. Hernia hiatal sin signos de complicación. Divertículos colónicos no complicados.